Tomografía computada de tórax

Descripción de hallazgos:
Árbol traqueo-bronquial principal permeable. No se observa imágenes de condensación. Algunos pequeños nódulos sólidos bilaterales, de distribución azarosa, el mayor de 6 mm en el segmento apical del lóbulo superior derecho (imagen 107). Mínimo enfisema centrolobulillar y paraseptal. Atelectasias lineales en lóbulo medio y língula. Superficies pleurales y pericardio sin alteraciones. Corazón de tamaño normal. Grandes vasos mediastínicos de trayecto y calibre normales. Calcificaciones en el arco aórtico. No se observa linfonodos mediastínicos aumentados de tamaño. Esqueleto torácico sin lesiones infiltrativas evidentes. Fracturas por aplastamiento de cuerpos vertebrales de T10 y T11.

Impresión diagnóstica:
Pequeños nódulos pulmonares bilaterales, de etiología indeterminada. Ateromatosis aórtica. Fracturas por aplastamiento de T10 y T11.